Informe de TC de tórax

Hallazgos:
Examen técnicamente adecuado, con buena opacificación de la arteria pulmonar y sus ramas. No se observan defectos de llene en el árbol arterial pulmonar compatible con trombos. Tronco arteria pulmonar de 26 mm de diámetro. Cardiomegalia a expensas de cavidades izquierdas, con relación VD/VI < 1. Pericardio sin alteraciones Grandes vasos mediastínicos de trayecto y calibre normal. Leve calcificación parietal del origen de la arteria subclavia izquierda y del arco aórtico. Árbol traqueo-bronquial principal permeable. No se observan focos de condensación. Masa de aspecto neoplásico en el lóbulo medio de 50 x 40 mm. También se identifican múltiples nódulos pulmonares de aspecto secundario, los de mayor tamaño se ubican en el lóbulo superior derecho y presentan un centro necrótico. Leve derrame pleural izquierdo. Múltiples adenopatías de la cadena mamaria interna, paraaórticas, paratraqueales inferiores derechas, subcarinales e hiliares, las que miden hasta 41 mm de diámetro menor. Espondilosis dorsal. Esqueleto torácico sin lesiones traumáticas ni de aspecto agresivo. Incidentalmente en la región abdominal se observan múltiples lesiones hepáticas hipodensas, la de mayor tamaño se ubica en el lóbulo hepático izquierdo de 36 x 102 mm. También se identifica una masa retroperitoneal en el hemiabdomen izquierdo.

Impresión:
Examen sin evidencia de tromboembolismo pulmonar. Gran retroperitoneal izquierda de aspecto neoplásico Lesiones focales pulmonares y hepáticas de aspecto metastásico. Leve derrame pleural izquierdo. Cardiomegalia. Ateromatosis aórtica.